Antecedentes: Neutropenia febril.
Descripción de hallazgos: Vía aérea permeable. Banda atelectásicas subsegmentarias basales bilaterales. No se observan focos de condensación. Persisten los pequeños nódulos pulmonares bilaterales sin cambios. No han aparecido otros nódulos. Derrame pleural izquierdo laminar. Vía venosa en vena cava superior. Aorta y arteria pulmonar de calibre conservado. Corazón normal. Linfonodos hiliares y mediastínicos sin alteraciones. Esófago de grosor conservado. Estructura ósea sin lesiones.
Impresión diagnóstica: Bandas atelectásicas basales. Pequeños nódulos pulmonares inespecíficos. Mínimo derrame pleural izquierdo.